TC de tórax
Hallazgos: En el lóbulo inferior izquierdo se observan dos nódulos de 5 y 7 mm respectivamente, sin variaciones al comparar con estudio anterior. También se observa un nódulo adyacente a la cisura mayor a izquierda, también sin cambios. Granulomas calcificados en el pulmón derecho. Enfisema pulmonar. Superficies pleurales normales. Banda lineal de aspecto atelectásico en el lóbulo medio. Grandes vasos de configuración y calibre conservado. Linfonodos hiliares y mediastínicos sin alteración.
Impresión: Control de nódulos pulmonares sin cambios al comparar con estudio anterior.